TC de tórax
Hallazgos: Vía aérea principal permeable. Cambios quirúrgicos en el segmento posterior del lóbulo superior derecho. No se observan focos de condensación ni nódulos pulmonares mayores de 4 mm. Atelectasias subsegmentaria en lóbulo inferior derecho en la língula y en el lóbulo medio. Grandes vasos mediastínicos de trayecto y calibre normal. Corazón de tamaño normal. Nódulo prevascular ovalado, homogéneo y de contornos bien delimitados, con diámetro de 15 mm en el eje mayor. No se observa derrame pleural. Cambios post quirúrgicos a nivel de la unión esófago-gástrica.
Impresión diagnóstica: Cambios post quirúrgicos en el lóbulo superior derecho. Nódulo de mediastino anterior que puede corresponder a una adenopatía aislada o una lesión dependiente del timo.